TOMOGRAFÍA COMPUTADA DE TÓRAX

HALLAZGOS:
Árbol traqueobronquial principal permeable. Parénquima pulmonar adecuadamente insuflado, presentando enfisema pulmonar leve. Nódulo de 5 mm en lóbulo inferior derecho (imagen 186). Nódulo de 3 mm del lóbulo inferior derecho (imagen 172). Nódulo de 3 mm de lóbulo inferior izquierdo (imagen 199). Los nódulos descritos no han variado, y no observo nuevos nódulos. Atelectasia subsegmentaria de segmento inferior de la língula. Corazón y vasos mediastínicos de calibre y trayecto normal, no observo adenopatías mediastínicas. No hay derrame pleural, ni pericárdico.

IMPRESIÓN:
Sin evidencia de diseminación torácica. Nódulos pulmonares, estables Enfisema pulmonar leve.